Informe de TC de tórax

Descripción de hallazgos:
Árbol traqueo bronquial principal permeable. Bronquio traqueal derecho para el segmento apical del lóbulo superior, como variante anatómica. No se observa focos de condensación ni nódulos mayores a 4 mm. No se observa derrame pleural. Corazón de tamaño normal. Pericardio sin alteraciones. Grandes vasos mediastínicos de calibre y trayecto conservados. No se observa linfonodos mediastínicos aumentados de tamaño. Tejido tímico en mediastino anterior. En el mediastino superior prevascular se observa una imagen nodular bien delimitada con densidad de tejido adiposo, de 16 x 12 mm, sin cambios significativos, que puede corresponder a tejido tímico. Esqueleto torácico sin lesiones infiltrativas. Leve incurvación escoliótica de columna dorsal superior de convexidad izquierda. Fusión parcial de cuerpos vertebrales cervicales inferiores y dorsales medios.

Impresión diagnóstica:
Examen sin evidencias de diseminación intratorácica de primario conocido.